DESCRIPCIÓN DE HALLAZGOS: Árbol tráqueo-bronquial principal permeable. Grandes vasos mediastínicos de trayecto y calibre normales. Arteria pulmonar mide 28mm. Defecto de llenado en arteria segmentaria basal posterior del lóbulo derecho compatible con trombo. Pulmones bien insuflados, sin imágenes de condensación ni nódulos. Atelectasia de aspecto cicatricial en segmento apicoposterior y anterior del lóbulo superior izquierdo. Bandas atelectásicas subsegmentarias basales izquierdas. Mínimo derrame pleural izquierdo. Linfonodo paraesofágico de 8mm en eje corto. Corazón aumentado de tamaño. Nódulo tiroideo derecho. Linfonodos axilares aumentados de tamaño de hasta 13 mm de diámetro. Nódulo pleural derecho de 17 x 12 mm, sólido, homogeneo y bien delimitado.
IMPRESIÓN: Tromboembolismo segmentario basal posterior derecho, sin signos de sobrecarga ventricular derecha. Cardiomegalia. Leve derrame pleural izquierdo. Nódulo tiroideo derecho. Nódulo sólido pleural apical derecho de aspecto no agresivo. Linfonodos axilares bilaterales aumentados de tamaño